TC de tórax

Descripción de hallazgos:
Árbol traqueo- bronquial principal permeable. No se observa imágenes de condensación. Opacidad nodular pulmonar ovalada de 28 mm, adyacente a la pleura, que realza con el uso de contraste (80 UH), ubicado en segmento basal posterior del lóbulo inferior derecho, que se asociada a discreta incurvación de las estructuras broncovasculares adyacentes, sin variación significativa respecto a estudio de Junio de 2016. Imágenes lineales retractiles en los lóbulos superiores, asociado a bronquiectasias cilíndricas, signos de disminución de volumen pulmonar y numerosos nódulos de distintos tamaños, la mayoría calcificados. También se observa múltiples densidades lineales del parénquima pulmonar subpleural bilaterales. Moderado enfisema centrolobulillar y paraseptal bilateral, mayor hacia los lóbulos superiores. Engrosamiento liso de las hojas pleurales bilateral, mayor hacia la base derecha. No se observa placas pleurales calcificadas. No se observa derrame pericárdico. Corazón de tamaño normal. Grandes vasos mediastínicos de calibre normal. Placas de ateroma hipodensas aórticas. No se observa linfonodos mediastínicos aumentados de tamaño. Esqueleto torácico sin lesiones traumáticas ni destructivas. Nódulo hipodenso de aspecto quístico en segmento IV hepático de 15 mm. Pequeña hernia hiatal por deslizamiento.

Impresión:
Los hallazgos descritos son altamente sugerentes de enfermedad pleuropulmonar relacionada a asbesto. Opacidad nodular pulmonar basal derecha, sin cambios respecto a estudio previo, que pudiera corresponder a una atelectasia redonda o a una lesión neoplásica. Cambios de aspecto secuelar pulmonar en lóbulos superiores. Enfisema pulmonar moderado.